Tomografía computada de tórax

Descripción de hallazgos:
Árbol traqueobronquial permeable. No se observa focos de condensación ni de vidrio esmerilado. Tampoco nódulos pulmonares de carácter sospechoso. Ascenso de la cúpula frénica derecha. Bandas atelectásicas basales derechas. Corazón y grandes vasos de aspecto normal. Pericardio sin alteraciones. No se observa derrame pleural. No se observa adenopatías. Pared torácica sin lesiones traumáticas ni infiltrativas. Algunos signos de daño hepático crónico y esteatosis hepática difusa. Aumento de tamaño del riñón izquierdo, con aumento de atenuación del tejido adiposo adyacente, hidronefrosis y adenopatías hiliares.

Impresión:
Sin evidencias de neumonía.